Descripción de hallazgos: Vía aérea principal permeable. No se observa focos de condensación. Nódulos pulmonares y opacidades nodulares bilaterales, en número mayor a 10, el de mayor tamaño en el segmento basal posterior del lóbulo inferior izquierdo de 8 mm. No se observa derrame pleural. Grandes vasos mediastínicos permeables y de calibre conservado. Calcificaciones parietales aórticas. Corazón de tamaño normal. Calcificaciones coronarias. Linfonodos paracardíaco derecho de 7 mm. Nódulos tiroideos bilaterales, el mayor hipodenso a izquierda de 11 mm. Esqueleto torácico sin lesiones destructivas.
Impresión: Nódulos y opacidades nodulares pulmonares bilaterales, pueden corresponder a implantes secundarios. Adenopatía paracardíaca derecha. Ateromatosis aortocoronaria.